Informe de TC de tórax
Descripción de hallazgos: Vía aérea principal permeable. Pulmones adecuadamente insuflados. Múltiples focos de vidrio esmerilado y condensación de predominio periférico y basal en todos los lóbulos pulmonares. Atelectasia subsegmentaria bibasales. No identifico nódulos sospechosos. No se aprecia derrame pleural ni neumotórax. Corazón de tamaño normal, sin derrame pericárdico. Algunas calcificaciones en arteria coronaria derecha y plano valvular aórtico. Grandes vasos mediastínicos de trayecto y calibre normales. No identifica adenopatías mediastínicas. Esqueleto torácico sin lesiones de aspecto agresivo. Vesícula parcialmente distendida con cálculos en el bacinete.
Impresión: Neumonía multifocal con patrón altamente sugerente de COVID 19. Colecistolitiasis.